INFORME DE TC DE TÓRAX
HALLAZGOS: Han desaparecido las imágenes de trombos que comprometían arterias segmentarias basales del lobulo inferior derecho, língula y lobulo inferior. El tronco de la arteria pulmonar es de calibre normal. No hay dilatación de cavidades derechas. En el parénquima pulmonar no se observan imágenes sugerentes de infarto o hemorragia. Tráquea y bronquios principales permeables. Ateromatosis aórtica. Hernia hiatal paraesofagica, con ascenso del estómago.
IMPRESIÓN: Control de tromboembolismo pulmonar. Desaparición de las imágenes de trombo. Hernia diafragmatica paraesofágica